INFORME DE TC DE TÓRAX

HALLAZGOS:
Se logra adecuado contraste a nivel de arteria pulmonar y sus ramas segmentarias. No se identifica defectos de llene endoluminales sugerentes de trombos. Arteria pulmonar aumentada de calibre, mide hasta 3,1 cm de diámetro máximo. La relación ventrículo derecho - ventrículo izquierdo es mayor a 1. No se observa desviación del tabique interventricular hacia la izquierda. Raíz aórtica plano valvular 2,8 cm, plano sinusal 3,6 cm unión sinotubular 3,0 cm. Aorta ascendente 3,3 cm Arco aórtico proximal 3,3 cm Arco aórtico distal 3,2 cm Istmo 4,0 cm. Aorta descendente proximal 4,6 cm. Aorta descendente tercio medio 2,6cm Aorta descendente supradiafragmática 3,0 cm. Numerosas placas de ateroma calcificadas y no calcificadas, que no determinan estenosis significativa. Corazón de tamaño normal, sin derrame pericárdico. Árbol tráqueo-bronquial principal de calibre normal y permeable. Pulmones hipoinsuflados, con pequeños focos aislados de fibrosis cortical, inespecificos. Nódulo calcificado de 3mm en el segmento apicoposterior del LSI. No hay derrame pleural ni neumotórax. No se observa linfonodos mediastínicos mayores a 10 mm. Aumento de volumen tiroideo a expensas del lóbulo izquierdo.

IMPRESIÓN DIAGNÓSTICA:
Aneurisma de la aorta descendente proximal. Dilatacion del arco aortico. Aumento de volumen tiroideo que se sugiere estudiar en forma dirigida.